Hallazgos:
Árbol tráqueo-bronquial principal permeable. Grandes vasos mediastínicos de trayecto y calibre normal. Calcificaciones aórticas y coronarias, stent coronarios en DA. Pulmones bien insuflados, sin imágenes de condensación. Nódulos calcificados de hasta 2 mm, de aspecto benigno. Atelectasia subsegmentaria basal derecha No se observa derrame pleural. No se observa linfonodos mediastínicos aumentados de tamaño. Corazón de tamaño normal.

Impresión:
Ateromatosis aórtica y coronaria.